Tomografía computada de tórax
Hallazgos: Árbol traqueo-bronquial principal permeable. Pulmones adecuadamente insuflados, sin imágenes de condensación ni nódulos sospechosos. Micronódulos calcificados en el lóbulo inferior derecho, inespecíficos. Superficies pleurales y pericardio sin alteraciones. Corazón de tamaño normal. Grandes vasos mediastínicos de trayecto y calibre normales. Algunas placas ateromatosas calcificadas en la aorta. No se observa adenopatías. No se observa lesiones óseas traumáticas ni destructivas. Pequeña hernia diafragmática posterior derecha con contenido adiposo, sin signos de complicación.
Impresión: Sin evidencias de diseminación secundaria. Ateromatosis aórtica.